TC de tórax
Hallazgos: Vía aérea principal permeable. Persiste el aumento de atenuación en vidrio esmerilado en el aspecto lateral del LM y del LID, asociado a atelectasias subsegmentarias y áreas de fibrosis. Cambios post quirúrgicos de la pared torácica anterior derecha, sin variaciones respecto a estudio previo. No se observa nódulos sospechosos. No se aprecia derrame pleural. Corazón de tamaño normal. No se observa derrame pericárdico. Grandes vasos mediastínicos de calibre y trayectos normales. Resección de los segmentos anteriores de la 5ta a la 10ª costilla 1+, y defecto de la pared muscular tóraco abdominal derecha postquirúrgico. Resto de estructuras óseas intratorácicas sin lesiones destructivas.
Impresión: Cambios post quirúrgicos de pared torácica derecha, sin variaciones respecto a estudio previo.